TC de tórax

Hallazgos:
Árbol traqueo-bronquial principal permeable. Tenues opacidades mal delimitadas en vidrio esmerilado en el lóbulo superior izquierdo que miden aproximadamente 30 mm, posiblemente en contexto inflamatorio-infeccioso. Nódulo subpleural en el segmento basal lateral del lóbulo inferior derecho, que mide 5 mm. Ha aparecido leve derrame pleural bilateral, leve a derecha y mínimo a izquierda, asociado a bandas atelectásicas lineales bibasales. pericardio sin alteraciones. Grandes vasos mediastínicos de calibre y trayecto habituales. Signos de trombosis oclusiva del tronco venoso derecho, y el segmento evaluable de la vena yugular interna y subclavia derechas asociado a aumento de la densidad del tejido adiposo perivascular y pequeñas adenopatías regionales, consistente con tromboflebitis. No se observan linfonodos mediastínicos mayores a 10 mm. Corazón de tamaño normal. No se identifica lesiones óseas infiltrativas o destructivas.

Impresión:
Opacidades en vidrio esmerilado del lóbulo superior izquierdo, posiblemente inflamatorio-infeccioso. Leve derrame pleural bilateral, asociada a atelectasias lineales bibasales. Tromboflebitis yugulo subclavia, y del tronco venoso braquiocefálico a derecha.